Informe de TC de tórax
Hallazgos: Árbol traqueobronquial permeable. Pulmones adecuadamente insuflados, sin imágenes de condensación ni nódulos sospechosos. Superficies pleurales y pericardio sin alteraciones. Grandes vasos mediastínicos de calibre conservado. Corazón de tamaño normal. No se observan linfonodos mediastínicos aumentadas de tamaño No se observan lesiones óseas destructivas en el esqueleto torácico.
Impresión: Sin evidencia de diseminación en el tórax.